Descripción de hallazgos: Vía aérea principal permeable. No se observa imágenes de condensación. No se observa nódulos mayores de 4 mm. Pequeño nódulo completamente calcificado, en el segmento basal lateral del lóbulo inferior derecho, mide 2 mm (imagen 201), benigno. Superficies pleurales y pericardio sin alteraciones. No se observa derrame pleural. Aumento de tamaño de la aurícula izquierda. Ateromatosis cálcica en arterias coronarias. No se observa derrame pericárdico. Nódulo calcificado paracardíaco izquierdo, inespecífico. Grandes vasos mediastínicos trayecto y calibre conservados. Ateromatosis cálcica aortica. No se observa linfonodos mediastínicos aumentados de tamaño Reservorio de quimioterapia en el tejido celular subcutáneo, sobre región pectoral derecha con extremo distal en aurícula derecha. Esqueleto torácico sin lesiones infiltrativas. Espondilosis dorsal multisegmentaria
Impresión diagnóstica: Examen sin evidencias de diseminación secundaria torácica. Ateromatosis cálcica aorto-coronaria. Cardiomegalia leve.